TC de tórax
Hallazgos: Imágenes de enfisema paraseptal y centroacinar. Densidades lineales irregulares de aspecto cicatricial en el vértice del lóbulo superior derecho. Densidades centrolobulillares dispersas en ambos campos pulmonares. Algunas áreas parchadas de atenuación en vidrio esmerilado, de distribución preferentemente periféricas y hacia las bases. No se observa panalización. El árbol traqueo bronquial principal se observa permeable. Se observa algunos linfonodos mediastínicos menores de 10 mm de diámetro en situación paratraqueal bilaterales y prevasculares.. En la región aortopulmonar se identifica un linfonodo discretamente aumentado de tamaño de 13 mm de diámetro. Calcificaciones parietales aórticas. Cámaras cardíacas de tamaño normal. Calcificaciones en arterias coronarias. No se observa derrame pleural.
Impresión: Los hallazgos descritos son compatibles con enfermedad pulmonar relacionada al tabaco, posiblemente bronquiolitis respiratoria asociada a enfemedad intersticial. Las zonas de vidrio esmerilado de mayor extensión en las bases pueden corresponder a un componente de neumonia descamativa. Enfisema. Ateromatosis cálcica aórtica y coronaria.